TC de tórax
Hallazgos: Árbol tráqueo-bronquial principal permeable. Grandes vasos mediastínicos de trayecto y calibre normal. Pulmones bien insuflados, sin imágenes de condensación ni nódulos. No se observan placas pleurales, hay un par de calcificaciones pleurales arciformes hacia posterior a izquierda. No se observa derrame pleural. No se observa linfonodos mediastínicos aumentados de tamaño. Nódulos linfáticos calcificados. Corazón de tamaño normal.
Impresión: Examen sin evidencia de enfermedad pleural por asbesto, pequeñas calcificaciones pleurales inespecificas a izquierda.